Hallazgos: Árbol tráqueo bronquial principal permeable. No se observa focos de condensación. Bandas atelectásicas bibasales. Nódulo de 5 mm en el segmento apicoposterior (imagen 115) del LSI. Nódulo de 6 mm, subpleural, en el segmento lingular superior (imagen 199). Superficies pleurales y pericardio sin alteraciones. Corazón de tamaño normal. Grandes vasos mediastínicos de calibre y trayecto normales. Linfonodos cervical inferior izquierdo y retrocrurales derechos aumentados de tamaño, el mayor cervical de 22 mm. Esqueleto óseo sin lesiones destructivas evidentes.
Impresión: Nódulos pulmonares bilaterales, inespecíficos. Adenopatías cervical inferior izquierda y retrocrurales derechas.